Informe de TC de tórax
Hallazgos: Tráquea y vía aérea central permeable de calibre normal. Pulmones bien expandidos, de volumen y arquitectura normales. Corazón y estructuras vasculares mediastínicas de calibre y trayecto normal. No hay adenopatías mediastínicas ni supraclaviculares. En el segmento lateral del lóbulo inferior derecho se observa un nódulo de 3 mm (imagen 103), que debe corresponder a nódulo descrito en estudio previo. No observo nódulos pulmonares sospechosos. No hay lesiones óseas destructivas. Escoliosis dorsal en S, con curva superior de convexidad izquierda.
Impresión: Diminuto nódulo pulmonar, sugerente de linfonodo. Escoliosis dorsal.